Tomografía computada de tórax
Hallazgos: Vía aérea central principal permeable. Pulmones adecuadamente insuflados, sin imágenes de condensación ni nódulos pulmonares de aspecto sospechoso. Nódulo calcificado apical izquierdo de 2 mm, benigno y un nódulo poligonal de 4 mm adosado a la cisura izquierda, con aspecto de linfonodo intrapulmonar. Superficies pleurales y pericardio sin alteraciones. En particular no identifico derrame pleural ni pericárdico. Grandes vasos mediastínicos de calibre conservado y permeables. Corazón de tamaño normal. Algunas adenopatías axilares y retropectorales bilaterales de morfología redondeada, que miden hasta 14 mm a izquierda y 13 mm a derecha en su eje axial menor. Linfonodos en cadenas mamarias internas de tamaño conservado, con uno visible a izquierda de 2 mm. Linfonodos mediastínicos menores de 10 mm y algunos hiliares miden hasta 9 mm en forma bilateral. Pequeños linfonodos en el ligamento pulmonar, en situación periesofágica y paraaórtica que miden hasta 5 mm. Esqueleto torácico sin lesiones agresivas evidentes.
Impresión: Pequeñas adenopatías axilares y retropectorales bilaterales, inespecíficas. Estudio torácico sin signos de enfermedad pulmonar intersticial.